Informe de TC de tórax

Descripción de hallazgos:
Artefacto por movimiento respiratorio, que degrada la calidad del estudio. Vía aérea principal permeable, con aumento de grosor difuso de las paredes bronquiales y algunas impactaciones mucosas de la vía aérea distal. Atelectasia de los lóbulos superiores, especialmente del derecho, asociado a la presencia de bronquiectasias quísticas. También se observa algunas bronquiectasias en el segmento medial del lóbulo medio, segmento superior del lóbulo inferior izquierdo y periferia del lóbulo inferior derecho. No se observa focos de condensación ni nódulos pulmonares sospechosos. Tenue opacidades en vidrio esmerilado basales pulmonares derechas. No se observa derrame pleural. El tronco arteria pulmonar mide 30 mm. Placas de ateroma parietales parcialmente calcificadas aórticas. Aumento de tamaño del VD. No se observa derrame pericárdico. Linfonodos mediastínicos de tamaño normal, algunos calcificados. Esqueleto torácico sin lesiones infiltrativas.

Impresión diagnóstica:
Atelectasias cicatriciales en lóbulos superiores, compatibles con secuelas de TBC. Leve aumento de calibre de la arteria pulmonar. Dilatación ventricular derecha. Ateromatosis aórtica.